Informe de TC de tórax

Hallazgos:
Árbol tráqueo bronquial principal permeable. Parénquima pulmonar de estructura conservada, sin focos de condensación. Enfisema centrolobulillar y paraseptal. Los nódulos descritos en LSD, LM y LSI no presentan cambios respecto al examen previo. No se observa derrame pleural. Grandes vasos mediastínicos de calibre normal. Calcificaciones parietales aorticas. Corazón de tamaño normal. Pericardio sin alteraciones. No se observan linfonodos mediastínicos mayores a 10 mm. Esqueleto torácico sin alteraciones.

Impresión:
Nódulos pulmonares, sin cambios al comparar con examen previo. Leve enfisema pulmonar.